Hallazgos:
Árbol traqueo-bronquial principal permeable. Leve disminución de los focos de condensación y atelectasia bibasales y en segmento medial del LM. Opacidades en vidrio esmerilado apicales bilaterales, sin cambios significativos. Derrame pleural bilateral, de similar cuantía. Pericardio sin alteraciones. Corazón y grandes vasos mediastínicos sin alteraciones. No se observa linfonodos mediastínicos aumentados de tamaño. Resto sin cambios significativos.

Impresión:
Leve disminución de los focos de atelectasia y condensación bibasales y LM. Derrame pleural bilateral, de similar cuantía. Resto sin cambios.